INFORME DE TC DE TÓRAX

DESCRIPCIÓN DE HALLAZGOS:
Examen limitado en su evaluación por artefacto de movimiento. Árbol traqueo-bronquial principal permeable. Opacidades pulmonares nodulares algunas en vidrio esmerilado, predominantemente de distribución centrolobulillar, de predominio peribroncovascular y subpleural, principalmente a segmentos posteriores de lóbulos superiores e inferiores, con algunas opacidades lineales periféricas con morfología de árbol en brote. Dilatación bronquial cilíndrica y varicosa en todos los lóbulos, más destacado en los lóbulos inferiores. Enfisema paraseptal. Leve derrame pleural bilateral mayor izquierda. Grandes vasos mediastínicos de trayecto normal. Tronco de la arteria pulmonar aumentada de calibre, mide 35 mm. Placas de ateroma calcificadas en arco y porción descendente de la aorta, en origen de la arteria subclavia derecha y en arterias coronarias. Catéter venoso yugular izquierdo con extremo distal en aurícula derecha. Adenopatías mediastínicas pretraqueales, periaórticas de hasta 11 mmol Esófago dilatado con nivel hidroaéreo. Espondilosis dorsal multisegmentaria.

IMPRESIÓN:
Múltiples opacidades pulmonares nodulares bilateral algunas en vidrio esmerilado y adenopatías mediastínicas, sugerentes de compromiso infeccioso-inflamatorio. Signos de hipertensión pulmonar. Bronquiectasias bilaterales. Ateromatosis aórtica y coronaria. Dilatación esofágica.